Tomografía computada de tórax

Hallazgos:
Artefacto de movimiento respiratorio, que degrada la calidad de la imagen. Traqueostomía bien situada, a 44 mm de la carina. Tráquea y bronquios principales permeables. Atelectasias subsegmentarias bibasales, mayores a derecha. No se observa focos de condensación. No se observan nódulos pulmonares sospechosos. Catéter venoso central con extremo distal en aurícula derecha. Sonda enteral avanzada infradiafragmática. Pleura y pericardio sin alteraciones. Corazón de tamaño aumentado a expensas de las cámaras izquierdas. Calcificaciones en el plano valvular aórtico. Grandes vasos mediastínicos impresionan de calibre y trayecto normales. Linfonodos mediastínicos e hiliares de tamaño y características normales. Esqueleto torácico sin lesiones infiltrativas evidentes. Discreta irregularidad de la superficie de algunos arcos costales anteriores derechos, que puede ser secuelar traumática. Nódulos tiroideos hipodensos a izquierda. Nódulo sólido de 8 mm en la región mamaria derecha.

Impresión diagnóstica:
Atelectasias bibasales. Cardiomegalia, con dilatación ventricular izquierda. Nódulos tiroideos izquierdos.